Tomografía computada de tórax

Descripción de hallazgos:
Tráquea y bronquios principales permeables. Banda cicatricial en el segmento anterior de lóbulo superior izquierdo. Escaso reticulado subpleural basal posterior No se identifica condensación. Nódulo de 4 mm en el LSD (IM 76). Superficies pleurales lisas. Corazón de tamaño normal. Pericardio sin alteraciones. Grandes vasos mediastínicos de calibre conservado. El tronco de la arteria pulmonar mide 20 mm. Se identifican placas de ateroma calcificadas en aorta, sus ramas principales y arterias coronarias. Estenosis en el origen de la subclavia izquierda no significativa. No se visualizan linfonodos mediastínicos aumentados de tamaño. No se identifican lesiones óseas destructivas. Quistes simples renales bilaterales, el mayor a izquierda que mide 50 mm.

Impresión diagnóstica:
Atelectasia de aspecto cicatricial en el lóbulo superior izquierdo. Ateroesclerosis de aorta, ramas principales y arterias coronarias. Quistes simples renales bilaterales.